TC de tórax

Descripción de hallazgos:
Árbol tráqueo-bronquial principal permeable. Estructuras vasculares mediastínicas sin alteraciones. No se observa linfonodos mediastínicos aumentados de tamaño. Pequeños nódulos pulmonares bilaterales, sin cambios con respecto a TAC previo. Cámaras cardíacas de tamaño normal. Catéter de quimioterapia con su extremo distal en vena cava superior.

Impresión diagnóstica:
Control de nódulos pulmonares, todos estables en tamaño.